Informe de TC de tórax
Hallazgos: Árbol traqueo-bronquial principal permeable. Opacidades en vidrio esmerilado parcheadas, de morfología pseudonodulares, con distribución periférica y peribroncovascular, que comprometen todos los lóbulos pulmonares. Superficies pleurales y pericardio sin alteraciones. Corazón de tamaño normal. Grandes vasos mediastínicos de trayecto y calibre normales. No se observan linfonodos mediastínicos aumentados de tamaño. Linfonodos hiliares izquierdas calcificados. Esqueleto torácico sin lesiones. Diminución de la densidad hepática forma difusa.
Impresión: Hallazgos altamente sugerentes de neumonía por COVID-19 Esteatosis hepática.